Descripción de hallazgos: Aorta ascendente dilatada, alcanza un diámetro máximo de 43 mm. No identifico placas parietales calcificadas significativas en este segmento, tampoco a nivel del plano de la válvula aórtica. Placas cálcicas en el arco aórtico. Troncos vasculares supraaórticos de configuración habitual y calibre conservado, con algunas placas parietales calcificadas. Pericardio fino, sin derrame ni adherencias a la pared anterior del tórax. Distancia mínima entre el borde posterior del esternón y el pericardio de 3 mm, medido a nivel del cuerpo distal. Corazón de tamaño normal. Calcificaciones en vasos coronarios. Tronco arterial pulmonar de calibre normal. Árbol traqueo-bronquial principal permeable. Escasas secreciones a nivel de la tráquea. Leve engrosamiento bronquial bibasal. Pulmones sin imágenes de condensación ni nódulos sospechosos. No identifico derrame pleural. No se observan linfonodos mediastínicos aumentados de tamaño. Esqueleto torácico sin lesiones de aspecto agresivo. Disminución difusa de la densidad hepática.
Impresión: Dilatación de la aorta ascendente. Ateromatosis aortocoronaria. Esteatosis hepática difusa.